TOMOGRAFÍA COMPUTADA DE TÓRAX
HALLAZGOS: Tráquea y bronquios fuentes permeables. Engrosamiento de las paredes bronquiales bilateral asociado a fenómenos de impactación mucosa en la vía aérea periférica. Múltiples imágenes nodulares centrolobulillares con distribución en árbol en brote en lóbulo superior derecho, lóbulo medio, língula y lóbulos inferiores, de predominio periférico. Pequeños focos de relleno alveolar en la periferia de los lóbulos inferiores. No se observa derrame pleural ni neumotórax. Grandes vasos mediastínicos de calibre conservado, con placas de ateroma calcificadas en el arco aórtico y aorta descendente. Linfonodos mediastínicos prevasculares paratraqueales bilaterales superiores e inferiores y subcarinales levemente aumentados de tamaño. Posible fractura antigua del quinto arco costal anterior derecho.
IMPRESIÓN: Hallazgos compatibles con extensa bronquiolitis infecciosa. Linfonodos mediastínicos levemente aumentados de tamaño. Ateromatosis cálcica aórtica.